Informe de TC de tórax

Hallazgos:
Aorta torácica permeable y de calibre normal, no se observa flap de disección, hematoma intramural ni cambios inflamatorios periaórticos. Troncos supraaórticos permeables y de calibre normal en los orígenes. Corazón de tamaño normal, no se observa derrame pericárdico. Tampoco se identifica derrame pleural. Tronco arteria pulmonar permeable de calibre normal, así como sus ramas principales. Hernia hiatal por deslizamiento, con fondo gástrico ascendido al tórax. Vía aérea principal permeable. No se observa focos de condensación ni nódulos pulmonares de carácter sospechoso. Bandas atelectásicas en los lóbulos inferiores. Condensación en banda asociada a dilatación bronquiolar en el aspecto medial del lóbulo inferior derecho, que pudiera reflejar cambios fibróticos en relación a osteofitos vertebrales prominentes. Sin lesiones óseas de carácter agresivo ni traumático. En el mediastino visceral, a la izquierda del tronco de la arteria pulmonar, se observa un nódulo ovalado, bien delimitado, con densidad líquida, sin realce, bien delimitado de 27 x 11 mm, sin alteraciones del tejido circundante, calcificaciones ni nódulos parietales. No se observaron adenopatías.

Impresión:
Sin evidencias de lesión aórtica aguda. Hernia hiatal. Lesión quística del mediastino visceral, inespecífica, pudiera corresponder a un quiste pericárdico.